Informe de TC de tórax

Descripción de hallazgos:
Examen limitado por adquisición en espiración. Vía aérea principal permeable, pero con abundantes secreciones en la tráquea distal y en el segmento proximal del bronquio fuente izquierdo, así como en bronquios segmentarios del lóbulos inferiores, mayor a izquierda. Engrosamiento difuso de las paredes bronquiales. Áreas de condensación mal delimitadas que comprometen los segmentos basales posterior y lateral del lóbulo inferior izquierdo. Vidrio esmerilado bilateral y patrón de atenuación en mosaico, impresiona dado por adquisición en espiración, sin embargo, en el lóbulo superior izquierdo se observa un área de baja densidad y menor calibre de los vasos, que sugiere atrapamiento aéreo. Banda parenquimatosa en el segmento apicoposterior del lóbulo superior izquierdo. Pequeños nódulos hipodensos tiroideos. Grandes vasos mediastínicos permeables y de calibre normal. Placas de ateroma calcificadas y no calcificadas en aorta y troncos supraaórticos, una de superficie irregular en el origen de la arteria subclavia izquierda. Corazón de tamaño normal, no se observa derrame pericárdico. Linfonodos mediastínicos paratraqueales superiores e inferiores derechos, levemente aumentados de tamaño hasta 10 mm. Otros linfonodos hiliares y mediastínicos menores de 10 mm. Linfonodo subcarinal calcificado. No se observa derrame pleural. Sin lesiones óseas de carácter agresivo.

Impresión:
Foco condensación del lóbulo inferior izquierdo, compatible con neumonía, con patrón no sugerente de Covid 19. Obstrucción parcial de la tráquea, bronquio fuente izquierdo y bronquios de lóbulos inferiores por secreciones. Ateromatosis aórtica y de troncos supraaórticos. Pequeñas adenopatías mediastínicas derechas. Pequeños nódulos tiroideos.